Informe de TC de tórax

Descripción de hallazgos:
Árbol traqueo bronquial principal permeable. Los mayoría de los nódulos pulmonares han aumentado levemente de tamaño entre 1 y 2 mm. P.ej. un nódulo ubicado en el lóbulo medio que medía 10 mm actualmente mide 11,7 mm; otro nódulo que medía 7,7 mm, mide 9,3 mm en este control. No se observan imágenes de condensación. Leve enfisema paraseptal en ambos lóbulos superiores. Superficies pleurales y pericardio sin alteraciones. Grandes vasos mediastínicos de calibre y trayecto conservado. Corazón de tamaño normal. Ateromatosis coronaria. Adenopatía paracardiaca derecha, mide 11 mm de eje menor, sin cambios. Adenopatías en cadena mamaria derecha de hasta 6 mm. No se observan linfonodos mediastínicos, supraclaviculares ni axilares aumentados de tamaño. Reservorio de quimioterapia en región pectoral derecha con extremo distal en vena cava superior. Foco esclerótico en el arco anterior del quinto arco costal derecho, sin cambios.

Impresión:
Aumento de tamaño de nódulos pulmonares bilaterales. Adenopatía paracardíaca derecha y en cadena mamaria interna derecha sin cambios. Enfisema pulmonar.